Hallazgos:
Corazón y vasos mediastino de calibre y trayecto normal, no hay adenopatías mediastínicas. Hernia hiatal de contenido adiposo. Placas cálcicas aórtica y coronaria. No hay alteración de la pleura, ni el pericardio. La tráquea y bronquios principales son permeables. Parénquima pulmonar parcialmente insuflados, presentando opacidad hipo ventilatoria en la región basal posterior de lóbulos inferiores, sin masa o nódulos sospechosos. No observo evidencia de enfermedad pulmonar intersticial. No observo lesiones óseas destructivas.

Impresión:
Ateromatosis cálcica aortocoronaria. Hernia hiatal.